Informe de TC de tórax
Descripción de hallazgos: Arbol tráqueo bronquial principal permeable. Nódulo paracisural de 3 mm. de diámetro en el segmento lateral del lóbulo medio, sin cambios Estructuras vasculares mediastínicas sin alteraciones. No se observa linfonodos mediastínicos aumentados de tamaño. Cámaras cardíacas de tamaño normal. No se observa derrame pleural. No se observa derrame pericárdico.
Impresión: Pequeño nódulo de naturaleza indeterminada en el lóbulo medio, sin cambios.